TC de tórax

Descripción de hallazgos:
Vía aérea principal permeable. Como variante anatomica se observa esbozo de bronquio supernumerario (bronquio cardíaco) originandose en la pared medial del bronquio intermedio. No se observa imágenes de condensación. Nódulos pulmonares izquierdos de 4 mm. completamente calcificados, benignos. No se observa derrame pleural ni neumotórax. Aorta torácica de calibre conservado. El tronco de la arteria pulmonar mide hasta 30 mm. Corazón de tamaño conservado. Calcificaciones en arterias coronarias. Linfonodos mediastínicos de tamaño normal. Disminución difusa de la densidad hepática compatible con infiltración grasa. Fracturas costales izquierdas de aspecto antiguo.

Impresión:
Ateromatosis cálcica de arterias coronarias. Esteatosis hepática difusa.